Informe de TC de tórax
Hallazgos: Árbol traqueobronquial permeable. No se observa imágenes de condensación ni nódulos sospechosos. Atelectasia parcial de lóbulos inferiores, mayor a izquierda. Derrame pleural bilateral leve a derecha y moderado a izquierda, con componente intracisural. No se observa signos de loculación ni engrosamientos pleurales, el líquido tiene densidad de agua. Aumento de calibre del tronco arterial pulmonar, de 33 de diámetro. El diámetro de aorta ascendente es de 35 mm. Aorta descendente de calibre conservado. Corazón de tamaño conservado. No se observa linfonodos mediastínicos mayores de 10 mm. Pequeño nódulo hipodenso tiroideo derecho. Espondilosis dorsal bajo. No se observan lesiones óseas destructivas en el esqueleto torácico.
Impresión: Derrame pleural bilateral, mayor a izquierda. Dilatación del tronco arterial pulmonar sugerente de hipertensión pulmonar.